TOMOGRAFÍA COMPUTADA DE TÓRAX
HALLAZGOS: Vía aérea central permeable. Parénquima pulmonar de volumen y arquitectura normal, presentando enfisema leve. Numerosos nódulos pulmonares de distribución al azar y predominio basal, compatibles con implantes, los de mayor tamaño corresponden a nódulo paracardíaco en lóbulo inferior izquierdo de 10 mm (imagen 211) que en estudio previo medía 8 mm, y un nódulo de 8 mm en lóbulo inferior izquierdo (imagen 232) que en estudio previo medía 9 mm. No observo nódulos pulmonares nuevos. Corazón de tamaño normal. Aorta torácica elongada y tortuosa. No observo linfoadenopatías hiliares o mediastínicas. No hay alteración de la pleura, ni el pericardio. En el esqueleto torácico no observo lesión destructiva.
IMPRESIÓN: Neoplasia diseminada, con implantes pulmonares, que no muestran variaciones significativas al comparar con estudio previo.